Descripción de hallazgos:
Vía aérea principal permeable. Opacidad alveolar nodular de aproximadamente 21 mm. En la periferia del segmento basal lateral del lóbulo inferior derecho, subpleural. Algunas opacidades nodulares más pequeñas en el mismo lóbulo. Algunos nódulos pulmonares bilaterales de hasta 3 mm. No se observa derrame pleural. Aumento de calibre de la aorta ascendente hasta 40 mm. Tronco de la arteria pulmonar mide 30 mm. Corazón de tamaño conservado. Linfonodos mediastínicos de tamaño normal. Pequeña hernia hiatal por deslizamiento .

Impresión:
Opacidad nodular focal en el lóbulo inferior derecho, que pudiera ser de naturaleza inflamatoria. Se sugiere control en 6-8 semanas. Pequeños nódulos pulmonares bilaterales de naturaleza indeterminada. Leve dilatación de aorta ascendente.